Hallazgos: Arbol tráqueo bronquial principal permeable. Opacidades en vidrio esmerilado bilaterales periféricas simétricas, más acentuadas hacia las bases, con algunas áreas de opacidades reticulares y bronquiolectasias subpleurales, en los segmentos posteriores de lóbulo inferior derecho. Escasas imágenes de enfisema. No se observan focos de condensación ni nódulos pulmonares sospechosos. Superficies pleurales normales, sin derrame. Aneurisma de la aorta ascendente de 50 mm. La raíz aórtica mide 41 mm de la región sinusal. Aterosclerosis aórtica. Arteria pulmonar de calibre conservado. Dilatación de la vena ácigos secundario a la presencia de una vena cava inferior izquierda. Corazón de tamaño normal. Calcificaciones en la válvula aórtica. No se observan adenopatías hiliares o mediastínicas. No se identifica lesiones óseas destructivas.
Impresión: Examen sin hallazgos sugerentes de diseminación secundaria. Leve enfisema. Signos de enfermedad pulmonar intersticial inicial. Aneurisma de la aorta ascendente sin signos de complicación Valvulopatía aórtica.